TOMOGRAFÍA COMPUTADA DE TÓRAX

DESCRIPCIÓN DE HALLAZGOS:
Árbol tráqueo-bronquial principal permeable. Grandes vasos mediastínicos de trayecto y calibre normal. Ateromatosis cálcica de aorta y vasos principales. Pulmones bien insuflados, sin imágenes de condensación. Nódulos pulmonares bilaterales de distintos tamaños, el mayor en segmento lateral lóbulo medio de 15mm ubicación subpleural (imagen 146). En el lóbulo inferior izquierdo se observa algunos nódulos endobronquiales, con imágenes en árbol en brote a distal, por obstrucción. No se observa derrame pleural. Linfonodos aortopulmonares, subcarinales e hiliares bilaterales, aumentados de tamaño (hasta 10mm), con centro hipodenso. Corazón de tamaño normal. Pequeña hernia hiatal por deslizamiento. Masa retroperitoneal infiltrante a estructuras vecinas. Imagen de sustitución ósea esclerótica en cuerpo vertebral L3.

IMPRESIÓN DIAGNÓSTICA:
Nódulos pulmonares compatibles con metástasis. Adenopatías mediastínicas e hiliares, con centro necrótico. Masa retroperitoneal infiltrante a estructuras vecinas. Lesión de sustitución en L3.